Descripción de hallazgos:
Examen técnicamente adecuado con buena opacificación de la arteria pulmonar y sus ramas. Defectos de llene en la arteria del LSI y sus segmentos, arteria interlobar izquierda, del segmento anterior del LSD y basal posterior del LID. El tronco de la arteria pulmonar de mide 28 mm de diámetro. Corazón nuestra aumento de tamaño del VD, con relación VD/VI mayor a 1. Aorta torácica de calibre normal sin alteraciones parietales. Adenopatías mediastínicas paratraqueales e hiliares izquierdas de hasta 14 mm. Arbol tráqueo-bronquial principal permeable. Se identifican múltiples quistes pulmonares bilaterales, de diferentes tamaños, morfología heterogénea, de hasta 26 mm,y nódulos subsolidos de distribución difusa. Extenso foco de condensación, de baja densidad, en segmentos basales del lóbulo inferior izquierdo. No se identifica derrame pleural. Extensa compromiso esquelético con lesiones de predominio escleróticas en esternón, costillas y cuerpos vertebrales visibles, que sugieren enfermedad neoplásica diseminada.

Impresión:
Tromboembolismo pulmonar bilateral reciente, con signos de sobrecarga de VD Condensacion del LII Enfermedad pulmonar quistica difusa, asociada a múltiples nódulos, el diagnóstico diferencial incluye enfermedad metastásica e Histiocitos. Adenopatías mediastinicas e hiliares, Extenso compromiso de aspecto metastásico del esqueleto visible.